Tomografía computada de tórax

Hallazgos:
Examen técnicamente adecuado, con buena opacificación de arteria pulmonar y sus ramas. No se observan defectos de llene en el árbol arterial pulmonar compatibles con trombos de aspecto agudo. Disminución de calibre y ausencia de opacificación distal de las ramas segmentarias para el lóbulo medio. Se asocia a atelectasia parcial y bronquiectasias, de aspecto cicatricial. Tronco de la arteria pulmonar mide 27 mm de diámetro. Cámaras cardíacas de tamaño conservado, con relación de VD/VI menor de 1. Grandes vasos mediastínicos de trayecto y calibre conservado. Ateromatosis del arco aórtico. No se identifican linfonodos mediastínicos aumentado de tamaño. Superficies pleurales y pericardio sin alteraciones. Árbol traqueobronquial principal permeable. Pulmones sin imágenes de condensación ni nódulos sospechosos. Esqueleto torácico sin lesiones óseas de aspecto agresivo. Pequeña hernia hiatal por deslizamiento. Material denso en hilio derecho, pueden corresponder a calcificaciones.

Impresión:
Examen sin evidencia de tromboembolismo pulmonar agudo. Bronquiectasias y atelectasia parcial cicatricial, asociado a disminución del calibre de las ramas de la arteria pulmonar para el lóbulo medio. Correlacionar con antecedentes. Ateromatosis aórtica. Pequeña hernia hiatal.